TOMOGRAFÍA COMPUTADA DE TÓRAX

DESCRIPCIÓN DE HALLAZGOS:
En la base del lobulo inferior derecho se observa una imagen ovalada de contorno lobulado, de aproximadamente 10 cm de diametro craneo caudal y 5.8 cm de diámetro transversal que atravieza hacia el espacio subfénico posterior, contactando con el parénquima del lobulo hepatico derecho. El contenido es hipodenso en rango líquido. Su pared es fina en el polo inferior intraabdominal y mas gruesa en la porción intratorácica, posiblemente porque el parénquima pulmonar adyacente forma una pseudo pared . Los bronquios segmentarios basales del lobulo inferior se observa desplazados por esta lesión, y algunas ramas subsegmentarias finas se observan en el espesor de la pared, aunque sin evidencias categóricas de comunicación. Hay una fina lamina de gas periférico en el el interior de la lesión. Bandas atelectasicas en ambos lobulos inferiores. Árbol tráqueo-bronquial principal permeable. Grandes vasos mediastínicos de trayecto y calibre normal. No se observa derrame pleural. No se observa linfonodos mediastínicos aumentados de tamaño. Corazón de tamaño normal.

IMPRESIÓN DIAGNÓSTICA:
La imagen descrita es compatible con quiste hidatídico hepático migrado parcialmente a tórax y menos probablemente un absceso.